Informe de TC de tórax

Hallazgos:
Examen técnicamente adecuado, con buena opacificación de la arteria pulmonar y sus ramas. No se observa defectos de llene en el árbol arterial pulmonar compatibles con trombos. Aumento de calibre del tronco de la arteria pulmonar, mide de 36 mm de diámetro, sin cambios significativos. Cardiomegalia, con relación VD/VI mayor a 1, sin cambios. Moderado derrame pericárdico, de discreta mayor cuantía. Marcapaso bicameral en pared torácica izquierda, con electrodos en aurícula y ventrículo derechos. Resto de grandes vasos mediastínicos sin alteraciones. Adenopatías mediastínicas e hiliares bilaterales, las de mayor tamaño paratraqueal derecha de 26 mm y subaortica de 23 mm. Adenopatías supraclaviculares izquierdas, de hasta 16 mm, de similar tamaño respecto a examen previo. Moderado derrame pleural derecho, de mayor cuantía. Traquea y bronquios fuentes permeables, persiste engrosamiento peribroncovascular bilateral, de predominio derecho. Atelectasia completa del LM y condensación-atelectasia subtotal del LID, no visibles en examen previo. Engrosamiento septal liso y del intersticio axial difuso con áreas parcheadas de vidrio esmerilado en los segmentos ventilados del pulmón derecho, de predominio en lóbulo superior. Moderado engrosamiento intersticial de predominio axial en el lóbulo inferior izquierdo. Quistes enfisematosos aislados, sin cmabios. Nódulo sólido de 9 mm en el segmento superior del LID (imagen 158). Cambios degenerativos en columna dorsal, sin lesiones detsructivas evidentes.

Impresión diagnóstica:
Examen sin evidencias de tromboembolismo pulmonar. Hallazgos compatibles con linfangitis carcinomatosa, de predominio derecho, asociado a adenopatías mediastínicas, hiliares y supraclaviculares, de similar magnitud respecto a examen previo. Signos de hipertensión pulmonar, sin cambios. Moderado derrame pericardico y pleural derecho, de mayor magnitud. Atelectasia completa del LM y condensación-atelectasia subtotal del LID. Nódulo pulmonar derecho de naturaleza indeterminada.